Tomografía computada de tórax

Hallazgos:
Árbol traqueo-bronquial principal permeable. No se observa foco de condensación. Nódulos sólidos triangulares bilaterales, como por ej. en el lóbulo medio (imagen 195 y 211) y basal lateral del lóbulo inferior izquierdo (imagen 226), compatible con linfonodos pulmonares. No se observan nódulos sospechosos. Algunos nódulos centrolobulillares en vidrio esmerilado en la base, hacial lateral en el lóbulo superior derecho. Moderado enfisema centrolobulillar. No se observa derrame pleural. Corazón de tamaño normal. Superficie pericárdica sin alteraciones. Grandes vasos mediastínicos de calibre conservado. Placas de ateroma calcificadas en el arco aórtico y aorta descendente. No se observan adenopatías mediastínicas. Cambios degenerativos dorsolumbares. El esqueleto torácico no se observan lesiones óseas destructivas Lesión de aspecto quística en lóbulo hepático derecho de 48 mm. Pequeño nódulo suprarrenal izquierdo de 8 mm (densidad de -20UH) compatible con adenoma. Múltiples granulomas esplénicos calcificados. Lesión lipomatosa parcialmente visible en el plano del músculo oblicuo externo derecho

Impresión:
Enfisema pulmonar centrolobulillar. Nódulos centrolobulillares en vidrio esmerilado en el LSD, de aspecto inflamatorio. Ateromatosis aórtica.